Hallazgos: Tráquea y bronquios permeables, de calibre normal. Parénquima pulmonar sin focos de condensación. Nódulo de 3 mm el LM (imagen 81). Nódulo de morfología triangular en el LID (imagen 107). Superficies pleurales normales, sin derrame. Grandes vasos del mediastino de trayecto y calibre conservado. Corazón de tamaño normal. No se observan linfonodos hiliares o mediastínicos aumentados de tamaño. No se identifican lesiones óseas.
Impresión diagnóstica: Pequeños nódulos pulmonares derechos, con mayor probabilidad un hallazgo benigno.